TC de tórax
Descripción de hallazgos: Árbol traqueo bronquial principal permeable. Bronquiectasias y bronquioloectasias por tracción en segmento medial del lóbulo medio, asociadas a atelectasia cicatricial parcial. No se observan imágenes de condensación. Nódulos de 5 mm en el segmento apical del lóbulo superior derecho (imagen 64). Nódulo de 3 mm en el segmento medial del lóbulo inferior derecho (imagen 164). Nódulo subpleural de 3 mm en el segmento anterior del lóbulo inferior derecho (imagen 170). Nódulo de 4 mm en el segmento superior del lóbulo inferior izquierdo (imagen 150). Impactaciones mucosas en los segmentos posterior y lateral del lóbulo inferior derecho. Corazón de tamaño normal. Dilatación del tronco de la arteria pulmonar, mide 34 mm de diámetro. Restantes grandes vasos mediastínicos de trayecto y calibre normal. Ateromatosis calcificada aorto coronaria con compromiso de troncos supraaórticos. Adenopatía paratraqueal derecha y subaórtica de 10 mm. Superficies pleurales y pericardio sin alteraciones. No se observa derrame. No se observan lesiones óseas destructivas en esqueleto visible.
Impresión diagnóstica: Nódulos pulmonares bilaterales de naturaleza indeterminada. Signos de hipertensión pulmonar. Ateromatosis aorto coronaria. Linfonodos mediastínicos de tamaño en límite alto, inespecífico.